Informe de TC de tórax

Hallazgos:
Ateromatosis subclavia izquierda. Ateromatosis cálcica marginal del cayado aórtico, aorta descendente, de nacimiento de tronco celíaco y mesentérica superior. Aorta torácica con las siguientes medidas. Segmento Medida (mm) Anillo valvular aórtico 22 x 12 Porción sinusal 27 x 29 x 30 Unión sino-tubular 27 x 27 Aorta ascendente proximal 30 x 31 Aorta ascendente distal 29 x 30 Arco aórtico transverso 26 x 25 Arco aórtico distal 23 x 26 Istmo 26 x 27 Aorta descendente a nivel de AP derecha. 21 x 22 Aneurisma sacular 50 x 43 Aorta descendente post aneurisma 19 x 20 Aorta infradiafragmática 19 x 22 Aorta a la altura del tronco celíaco 19 x 20 Aorta a la altura de la arteria mesentérica superior 19 x 20 Aorta a la altura de las arterias renales 17 x 18 Aorta infrarrenal 14 x 16 Aneurisma sacular de la aorta infradiafragmática, a nivel de cuerpo vertebral T10, de dimensiones estables respecto a examen previo. Presenta una entrada ancha de 37 mm, sin cambios. No se identifican signos de rotura. No se observa otras dilataciones aneurismáticas. Tronco de la arteria pulmonar de 25 mm de diámetro. Corazón de tamaño normal. Calcificaciones del anillo mitral. Derrame pericárdico leve. Linfonodos mediastínicos de tamaño normal. Superficies pleurales sin alteraciones. Árbol traqueo-bronquial principal permeable. Pulmones adecuadamente insuflados, sin imágenes de condensación ni nódulos. Esqueleto torácico sin lesiones infiltrativas, con algunas lesiones degenerativas.

Impresión:
Control de aneurisma sacular de aorta descendente, sin cambios de tamaño ni signos de complicación.